TC de tórax
Hallazgos: Artefactos de movimiento, lo que degrada la calidad de la imagen. Vía aérea principal permeable. Pequeño foco de condensación atelectásico periférico de los lóbulos inferiores. Derrame pleural laminar bilateral. Grandes vasos mediastínicos de trayecto y calibre conservados. Corazón aumentado de tamaño. Linfonodos cervicales inferiores izquierdos de hasta 14 mm. No se observa linfonodos mediastínicos ni hiliiares mayores de 10 mm. Catéter venoso yugular derecho con extremo en vena cava superior. Pequeño foco de condensación atelectásico bibasales, asociado a derrame pleural laminar. Cardiomegalia. Adenopatías cervical izquierda.